Tomografía computada de tórax
Hallazgos: Arbol tráqueo bronquial principal permeable. Pulmones adecuadamente insuflados. El foco de consolidación de base pleural en el segmento basal antero-medial del lóbulo inferior izquierdo se ve representado solo por bandas parenquimatosas de aspecto residual. No se observan imágenes de nódulos. No identifico derrame pleural. Grandes vasos mediastínicos de trayecto y calibre conservado. El tronco de la arteria pulmonar mide 23 mm. Persiste linfonodos paratraqueales, subaórticos y paraórticos, aunque de menor tamaño y cuantía con respecto al examen previo. Corazón de tamaño conservado.
Impresión: Control de neumonía necrotizante del lóbulo inferior izquierdo, con disminución de tamaño del foco, e imágenes residuales de aspecto cicatricial. Linfonodo mediastínico sin cambios.